Descripción de hallazgos: Tráquea y bronquios principales permeables. Engrosamiento difuso de las paredes bronquiales. Grandes vasos mediastínicos de este calibre conservados. Tronco arteria pulmonar mide 29 mm. No se identifica imágenes de condensación. Nódulos pulmonares sólidos bilaterales a derecha de 4 mm en el segmento superior del lóbulo inferior derecho (imagen 122), de 3 mm en el segmento lateral del lóbulo medio (imagen 174), a izquierda de 2 mm en el segmento ápico posterior (imagen 107), 2 mm en segmento superior del lóbulo inferior (imagen 129). Superficies pleurales sin alteraciones. No se visualiza derrame pleural. Atelectasias en banda de la língula, del lóbulo medio y basales derechas. No se visualiza adenopatías mediastínicos ni hiliares. Corazón de tamaño normal. Leve derrame pericárdico. Esqueleto óseo torácico sin lesiones de aspecto infiltrativo. Pequeña hernia hiatal por deslizamiento. Hígado de contorno nodular y prominencia del caudado, con disminución difusa de la densidad. Presenta lesiones hipodensas de hasta 36 mm, posiblemente quistes.
Impresión: Pequeños nódulos pulmonares bilaterales, indeterminados. Hernia hiatal por deslizamiento. Algunos signos de daño hepático crónico.